Tomografía computada de tórax

Hallazgos:
Árbol traqueo-bronquial principal permeable. Como variante anatómica, se aprecia una cisura menor incompleta. Se ha resuelto el foco de condensación del segmento basal lateral del lóbulo inferior izquierdo, persistiendo impactación mucosa y pequeños nódulos centrolobulillares adyacentes con mínimo vidrio esmerilado. Además se visualizan otros nódulos no mayores de 2 mm en el resto del parénquima pulmonar. Pequeña banda atelectásica en el aspecto más inferior y anterior de la língula. Superficies pleurales y pericardio sin alteraciones. Corazón de tamaño normal. Grandes vasos mediastínicos de trayecto y calibre normales. Placas ateromatosas en arco aórtico y aorta descendente. No se observa linfonodos mediastínicos aumentados de tamaño. Pequeña hernia hiatal. Esqueleto torácico sin lesiones ósea infiltrativas. Cambios degenerativos de la columna dorsal e hipercifosis.

Impresión:
Resolución casi completa del foco de condensación del LII, persistiendo impactación mucosa y pequeños nódulos centrolobulillares adyacentes. Atelectasia subsegmentaria lingular. Ateromatosis aórtica cálcica.